Hallazgos: Vía aérea principal permeable, con bronquiectasias cilíndricas y quísticas en segmentos basales anteromedial y lateral del LII y discretas bronquiolectasias en los segmentos medial del LM y basal posterior del LII, algunas asociadas a nodulillos centrolobulillares y leve contenido endoluminal. Engrosamiento bronquial difuso. Tenues nódulos centrolobulillares en vidrio esmerilado de distribución periférica y predominio superior. Pequeños focos de relleno alveolar periféricos en el segmento basal anteromedial del lóbulo inferior izquierdo. Nódulos centrolobulillares periféricos agrupados en el segmento superior del lóbulo inferior derecho. Pequeño nódulo sólido de 4 mm en el segmento superior del LID (imagen 171) y otro nódulo sólido de 5 mm en el segmento lateral del LM (imagen 175). Patrón de atenuación en mosaico bibasal, con menor calibre de los vasos en los lóbulos de menor densidad. Leve enfisema paraseptal. Superficies pleurales y pericardio sin alteraciones. Corazón de tamaño normal. Grandes vasos mediastínicos de siguiente calibre normales. El tronco de la arteria pulmonar mide 26 mm. Linfonodo paratraqueal inferior derecho de 14 mm. No se identifican lesiones óseas traumáticas ni destructivas. Signos de daño hepático crónico, caracterizados por hipertrofia relativa del caudado y prominencia cisural. Nódulo suprarrenal derecho de 12 mm de diámetro y -24 UH.
Impresión: Bronquiectasias bilaterales, de predominio en lóbulo inferior izquierdo. Pequeños focos de relleno alveolar en el lóbulo inferior izquierdo y signos de bronquiolitis infecciosa en el segmento superior del lóbulo inferior derecho. Leve enfisema pulmonar y signos de bronquiolitis respiratoria, posiblemente en relación con hábito tabáquico. Adenopatía paratraqueal inferior derecha. Signos de daño hepático crónico y nódulo suprarrenal derecho compatible con adenoma.